TOMOGRAFÍA COMPUTADA DE TÓRAX

HALLAZGOS:
Enfermedad pulmonar difusa caracterizada por un patrón de atenuacion en mosaico con áreas en vidrio esmerilado, zonas de atenuación normal y áreas de mayor transparencia con escaso elementos vasculares. En los cortes en espiración se observa zonas de atrapamiento aéreo. En segmentos basales de ambos lóbulos inferiores y en el segmento lingular inferior se observan algunas bronquioloectasias por tracción que indican desarrollo de fibrosis. Escasos nódulos centrolobulillares en ambos pulmones. En el vértice del segmento apical del lóbulo superior derecho se observa una opacidad nodular con densidad mixta de aproximadamente 17 mm de diámetro en el eje mayor. En el vértice pulmonar izquierdo se observa una imagen de similar tamaño, de aproximadamente 11 mm de diámetro. Nódulo de 8 mm de diámetro en el segmento basal ántero-medial del lóbulo inferior izquierdo. El árbol traqueobronquial principal se observa permeable. El tronco de la arteria pulmonar se observa discretamente dilatado. Discreto aumento de tamaño de algunos linfonodos mediastínicos en el compartimento medio y prevascular. Discreto aumento de tamaño de cámaras cardiacas. Calcificaciones de arterias coronarias y en las paredes aórticas.

IMPRESIÓN:
Enfermedad pulmonar difusa con escaso desarrollo de fibrosis hacia las bases. Sus características hacen plantear la posibilidad de una alveolitis extrínseca. Opacidad focal de atenuación mixta que en el contexto de las restantes alteraciones posiblemente corresponde a una lesión inflamatoria. Sin embargo, si ésta persiste en un control precoz debiera considerarse la posibilidad de obtener correlación histológica. Ateromatosis cálcica aórtica coronaria. Dilatación del tronco de la arteria pulmonar compatible con hipertensión pulmonar. Nódulo de naturaleza indeterminada en el segmento ántero-medial del lóbulo inferior izquierdo.